Tomografía computada de tórax
Descripción de hallazgos: En la línea media de la región cervical inferior se identifica masa sólida heterogénea con calcificaciones en su espesor, de origen tiroideo, que rodea, comprime y desplaza la tráquea a la izquierda, contacta el aspecto anterior de los cuerpos vertebrales cervicales adyacentes y se extiende al mediastino superior. Resto de la vía aérea principal permeable. Múltiples nódulos y masas pulmonares bilaterales, bien definidos, de discreto predominio periférico y basal bilateral. Algunas de estas lesiones hacia medial se extienden al mediastino y contactan las estructuras hiliares broncovasculares, hacia cefálico y lateral invaden la pleura parietal y grasa extrapleural, sin evidente compromiso costal, mientras que hacia caudal contactan la pleura diafragmática. Engrosamiento septal bilateral, de predominio basal. Leve derrame pleural derecho. Corazón de tamaño normal. No se observa derrame pericárdico. Grandes vasos mediastínicos de calibre conservado. Ateromatosis aórtica. Adenopatías cervicales inferiores derechas y mediastínicas, la mayor en la región paratraqueal inferior derecha y mide 16 mm. Cambios inflamatorios de las partes blandas axilares derechas, inespecíficos. Hígado con prominencia cisural, presenta una lesión hipodensa en el segmento III. Adenopatía en el ligamento gastrohepático de 11 mm. Lesión esclerótica en el cuerpo vertebral D9 que puede corresponder a implante secundario
Impresión: Extenso bocio tiroideo multinodular de predominio derecho, con desplazamiento de la traquea en el cual se sugiere evalaución histológica. Múltiples nódulos y masas pulmonares bilaterales de aspecto metastásico. Engrosamiento septal bilateral, que puede estar en el contexto de linfangitis carcinomatosa. Leve derrame pleural derecho. Adenopatías cervicales inferiores derechas, mediastínicas y en ligamento gastrohepático, inespecíficas. Pequeña lesión hipodensa en el lóbulo hepático izquierdo, de naturaleza indeterminada. Ateromatosis aórtica. Lesión esclerótica en el cuerpo vertebral D9.